Tomografía computada de tórax
Hallazgos: Examen muy limitado por movimiento respiratorio. Árbol tráqueo-bronquial principal permeable. Grandes vasos mediastínicos de trayecto normal. Calcificaciones parietales de la aorta. Arteria pulmonar tiene diámetro de 31mm Pulmones hipoinsuflados a expensas de ambos lóbulos inferiores. Focos de relleno alveolar bibasales. Derrame pleural bilateral. Linfonodos paratraqueales aumentados de tamaño. Corazón aumentado de tamaño. Calcificaciones en válvula aórtica. Severa escoliosis dorsal dectroconvexa asociada a deformación toráxica.
Impresión diagnóstica: Opacidades de relleno alveolar bilateral. Derrame pleural bilatreral. Cardiomegalia asociada a hipertensión pulmonar. Ateroesclerosis aórtica. Escoliosis dorsal.